TC DE TÓRAX
HALLAZGOS: Árbol traqueobronquial principal permeable. Múltiples pequeños focos en vidrio esmerilado de distribución periférica, algunos de ellos con morfología redondeada, que comprometen los lóbulos inferiores y superiores. Atelectasias subsegmentarias en ambas bases. No se observan nódulos pulmonares de aspecto sospechoso. Superficies pleurales y pericardio sin alteraciones. Corazón de tamaño normal. Grandes vasos mediastínicos de trayecto de calibre normal. No se identifican linfonodos mediastínicos mayores de 10 mm. No se observan lesiones óseas de aspecto agresivo.
IMPRESIÓN: Neumonía multifocal, con patrón sugerente de COVID-19.